ANTECEDENTES: Se dispone de TC tórax de marzo del 2015.
HALLAZGOS: Árbol traqueo-bronquial principal permeable. No se observa focos de condensación ni nódulos sospechosos. Atelectasias subsegmentarias lingular superior y basales izquierdas. Aumento de número y tamaño de los engrosamientos nodulares de la superficie pleural izquierda, de distribución segmentaria. Los de mayor tamaño en la región basal posterior, mide aproximadamente 63 x 36 mm en el plano axial (previo 48 x 24 mm), improntando el esófago y la vena pulmonar inferior izquierda y en la pleura mediastínica adyacente a la primera porción de la aorta descendente de 64 x 29 mm (previo 38 x 15 mm). Las lesiones presentan densidad de partes blandas heterogénea, algunas de ellas con centro hipodenso. Estas lesiones también comprometen la cisura mayor. Ha aparecido una lesión pleural a nivel de la língula, de aproximadamente 54 por 35 mm, que se extiende al tejido adiposo en el pericárdico. Leve derrame pleural izquierdo, mayor que en examen previo. No se observa derrame ni engrosamientos pleurales a derecha. Corazón de tamaño normal. Pericardio sin alteraciones. Tenue calcificación de la válvula aórtica. Grandes vasos mediastínicos de trayecto conservado. Placas hipodensas parietales en aorta descendente. Linfonodos mediastínicos de hasta 10 mm en la región subaórtica. Pequeños linfonodos hiliares y izquierdos. No se observa adenopatías cervicales inferiores o axilares. No se identifica lesiones óseas traumáticas ni infiltrativas.
IMPRESIÓN: Engrosamiento nodular pleural izquierdo de mayor tamaño y extensión que en examen previo, según lo descrito, que puede ser de origen neoplásico. También considerar en el diagnóstico diferencial TBC pleural. Leve derrame pleural izquierdo, mayor que en examen previo.